TC de tórax
Descripción de hallazgos: Aorta torácica de calibre normal y permeable, sin imágenes parietales espontáneamente hiperdensas ni flap de disección. Troncos supraaórticos permeables y de calibre normal. Como variante, la arteria vertebral izquierda se origina del arco aórtico. Tronco de la arteria pulmonar de calibre normal. No se observa defectos de llene sugerentes de trombos en las ramas arteriales pulmonares principales. Corazón de tamaño normal. Leve cantidad de líquido pericárdico. Calcificaciones en arterias coronarias. Linfonodos hiliares bilaterales y periesofáficos aumentados de tamaño. Tráquea y bronquios fuentes permeables, con algunas secreciones en el lumen. Tubo endotraqueal con extremo a 40 mm de la carina. Secreciones en el bronquio lobar y segmentarios del lóbulo inferior izquierdo asociado a atelectasia completa y leve ascenso del hemidiafragma izquierdo ipsilateral. Enfisema pulmonar paraseptal y centrolobulillar bilateral. Leve derrame pleural izquierdo. No se observa neumotórax. Glándula tiroides difusamente aumentada de tamaño, de estructura heterogénea. Sonda enteral con extremo infradiafragmático. Catéter venoso yugular derecho con extremo en tronco venoso braquiocefálico derecho.
Impresión diagnóstica: Atelectasia completa del lóbulo inferior izquierdo con signos de obstrucción bronquial por secreciones. Linfonodos periesofágicos e hiliares bilatrerales aumentados de tamaño. Leve derrame pleural izquierdo. Enfisema pulmonar. Bocio difuso. Ateromatosis cálcica aórtica y de arterias coronarias.